INFORME DE TC DE TÓRAX
HALLAZGOS: Tráquea y bronquios fuentes permeables. Múltiples nódulos pulmonares sólidos bilaterales de distintos tamaños algunos impresionan de mayor tamaño que en estudio previo y otros se mantienen estables en tamaño. Masa sólida pulmonar de aproximadamente 43 x 38 mm ubicada en la región central de los segmentos basales del lóbulo inferior derecho, comprometiendo las estructuras broncovasculares adyacentes y determinando algunos fenómenos atelectásicos hacia distal, de mayor tamaño que en estudio previo. Ocupación parcial del lumen de los bronquiolos distales del lóbulo inferior derecho. Superficies pleurales y pericardio sin alteraciones. Aorta torácica de calibre conservado, con algunas placas de ateroma parcialmente calcificadas y en troncos supraaórticos. El tronco de la arteria pulmonar mide 34 mm. Corazón de tamaño normal. Múltiples adenopatías mediastinicas e hiliares bilaterales que han aumentado levemente de tamaño con respecto a tomografía previa, la adenopatía subcarinal mide actualmente 39 mm (previo 37) y la paratraqueal derecha 39 mm (previo 36)
IMPRESIÓN DIAGNÓSTICA: Masa pulmonar derecha y nódulos sólidos pulmonares bilaterales compatibles con implantes secundarios, de leve mayor tamaño que en estudio previo Adenopatías mediastinicas e hiliares bilaterales hipervasculares de leve mayor tamaño que en estudio previo. Aumento de calibre del tronco de la arteria pulmonar, hallazgo que puede traducir hipertensión pulmonar.